Informe de TC de tórax

Descripción de hallazgos:
Quiste esternoclavicular derecho. No se cuenta con exámenes previos. Hallazgos. Vía aérea principal permeable. No se observa focos de condensación ni nódulos pulmonares de carácter sospechoso. Superficie pleural lisa, sin derrame. Grandes vasos mediastínicos permeables y de calibre normal. Corazón de tamaño normal, no se observa derrame pericárdico. No se identificaron adenopatías. Sin lesiones óseas de carácter destructivo. La articulación esternoclavicular derecha presenta algunos cambios degenerativos y leve engrosamiento de la sinovial, sin cambios inflamatorios de los tejidos adyacentes ni lesiones quísticas.

Impresión:
Leve engrosamiento sinovial esternoclavicular derecho, inespecífico.